TOMOGRAFÍA COMPUTADA DE TÓRAX
DESCRIPCIÓN DE HALLAZGOS: Tráquea y bronquios principales permeables y de calibre conservado. Bandas atelectásicas segmentarias basales bilaterales y condensación subpleural basal posterior izquierda. Leve derrame pleural izquierdo, laminar. No se observan nódulos pulmonares. Grandes vasos de configuración y calibre conservado. Ateromatosis aórtica y de arterias coronarias. Corazón de tamaño normal. No se observan linfonodos hiliares o mediastínicos aumentados de tamaño. Linfonodo paracardíaco aumentado de tamaño, de 6 mm. Engrosamiento del esófago inferior adyacente a la unión esófago-gástrica. Glándulas suprarrenales normales. Vías venosas con extremos insinuados en aurícula derecha.
IMPRESIÓN DIAGNÓSTICA: Bandas atelectásicas basales bilaterales y leve condensación subpleural basal posterior izquierda. Discreto derrame pleural izquierdo. Ateromatosis aórtica.